Hallazgos:
Árbol traqueo-bronquial principal permeable. Pulmones sin imágenes de condensación. Nódulo pulmonar sólido en el segmento apical del lóbulo superior derecho de 3 mm (imagen 69), con características de posible linfonodo. Atelectasias subsegmentarias asociadas a bronquiectasias por tracción en el ápice derecho, cambios post-actínicos. Superficies pleurales y pericardio sin alteraciones. Corazón de tamaño normal. Grandes vasos mediastínicos de trayecto y calibre normales. No se observan adenopatías mediastínicas. Cambios degenerativos de la columna dorsal. Hemangioma en cuerpos vertebrales de T12 y L1. Cambios postquirúrgicos en pared torácica anterior derecha. Pequeños nódulos tiroideos.

Impresión diagnóstica:
No observo evidencia de diseminación torácica. Nódulos tiroideos.